Descripción de hallazgos:
Tráquea y bronquios principales permeables. Grandes vasos mediastínicos de calibre y configuración normal. Nódulo de 10 mm. en segmento basal anteromedial del LII. Nódulo de 4 mm en el segmento basal posterior del mismo segmento, sin cambios respecto a examen previo Nódulo de de 4 mm en el segmento basal posterior del lóbulo inferior izquierdo, Los nódulos mencionados se presentan sin cambios respecto a examen previo y no se han agregado nuevos. No observo derrame pleural. No se observan adenopatías mediastínicas e hiliares aumentadas de tamaño. Corazón de tamaño normal, no hay derrame pericárdico.

Impresión diagnóstica:
Nódulos pulmonares estables respecto a controles previos.